Hallazgos: Tráquea y bronquios principales permeables. Estructuras vasculares mediastínicas de trayecto y calibre normales. Escasas placas calcificadas en las paredes aórticas. Pequeños nódulos pulmonares inespecíficos periféricos menores de 3 mm de diámetro en el lóbulo superior izquierdo (imagen 40 y 51). Escasas imágenes de enfisema. Corazón de tamaño normal. Calcificaciones en arterias coronarias. Pericardio fino. No se observa linfonodos mediastínicos aumentados de tamaño. Nódulo tiroideo derecho de 17 mm. Calcificaciones y engrosamiento parietal de aspecto neoplásico en vesícula biliar. Leve dilatación de via biliar intrahepática. Quistes pancreáticos.
Impresión: Pequeños nódulos pulmonares inespecíficos. Ateromatosis aorto coronaria. Nódulo tiroideo. Sospecha de lesión neoplásica de vesícula biliar.